Hallazgos:
Tubo traqueal bien posicionado. Tráquea y bronquios principales permeables, escasas secreciones en la luz de ambos bronquios principales. Pulmones poco insuflados. Han disminuido las opacidades de bronquiolitis en lóbulos superiores. Persiste importante disminución de volumen del campo pulmonar derecho, asociado a una imagen redondeada bien delimitada en el lóbulo inferior, con características de atelectasia redonda, que no ha variado en forma significativa. En los segmentos basales especialmente posterior del LII se ha hecho evidente extenso foco de consolidación, marginado por bronquiolitis, que no era evidente en estudio previo. Persiste derrame pleural bilateral, actualmente es laminar, lo que representa disminución con respecto a estudio previo. Corazón de tamaño normal, pericardio levemente engrosado y con calcificaciones finas. Calcificación extensa del arco aórtico y aorta descendente. Sonda enteral por esófago torácico con extremo distal a nivel gástrico. Vía venosa subclavia derecha con extremo distal en vena cava superior.

Impresión:
Aparición de un foco de consolidación en LII previamente no visible. Disminución del derrame pleural bilateral. Disminución de los focos de bronquiolitis en lóbulos superiores. Persistencia de imagen de atelectasia redonda en LID. Leve engrosamiento y calcificaciones finas en pericardio que sugieren pericarditis constrictiva.